Descripción de hallazgos:
Artefacto de movimiento delimitada horas de examen. Tráquea y bronquios principales permeables. Secreciones mucosas y engrosamiento bronquial bilateral de predominio derecho. Focos de condensación en lóbulo superior y lóbulo inferior derecho asociadas a opacidades centrolobulillares en vidrio esmerilado, algunas de las cuales presentan patrón en árbol en brote. También se aprecia algunas opacidades centrolobulillares en el lóbulo inferior izquierdo. Atelectasias subsegmentarias bibasales y el lóbulo superior derecho. No se observa derrame pleural ni neumotórax. Corazón de tamaño conservado, con calcificación del plano valvular aórtico y mitral. Pericardio sin alteraciones. Grandes vasos mediastínicos de trayecto normal. Ateromatosis calcificada de arterias coronarias, aórtica y de vasos supraaórticos. No se identifica linfonodos mediastínicos aumentados de tamaño. Calcificación de linfonodos pretraqueales, subcarinales e hiliares derechos. Esqueleto torácico sin lesiones óseas traumáticas recientes ni de aspecto agresivo. Esteatosis hepática.

Impresión:
Focos de condensación y opacidades en vidrio esmerilado en lóbulo superior y lóbulo inferior derecho compatible con proceso inflamatorio infeccioso en evolucion.. Ateromatosis coronaria, aórtica y vasos supraaórticos.